INFORME DE TC DE TÓRAX

HALLAZGOS:
Tubo traqueal bien posicionado. Bronquios principales permeables, con moderada cantidad de secreciones ocupando en parte el bronquio izquierdo. Derrame pleural bilateral, que no ha variado respecto a estudio previo. Mínimo neumotórax apical derecho. Condensación atelectásica de ambos lóbulos inferiores, y segmento lateral del lóbulo medio, sin variaciones significativas. Los signos de edema intersticial han disminuido con respecto a estudio previo, presentando actualmente menor engrosamiento de los septos interlobulillares. Persiste focos pequeños de consolidación nodulares en ambos lóbulos superiores sin variación significativa. Enfisema pulmonar leve sin cambios. Recambio con prótesis de la aorta ascendente, y extensa disección residual que compromete todo el arco, y la aorta descendente torácica visible con falsa luz ampliamente permeable sin cambios. Persiste también el aneurisma con escasa trombosis marginal del ductus, sin variación. Troncos supraaórticos permeables presentando corta disección en sus orígenes. Poliadenopatías mediastínicas no confluentes de aspecto reactivo.

IMPRESIÓN:
Condensación atelectásica de lóbulos inferiores y derrame pleural bilateral sin variación significativa. Han disminuido los signos de edema intersticial. Mínimo neumotórax derecho. Disección aórtica residual a cirugía de disección tipo A, comprometiendo el arco y toda la aorta torácica descendente, con falsa luz ampliamente permeable.